TC de tórax
Hallazgos: Árbol traqueobronquial principal permeable. No se observan imágenes de condensación . Pequeño nodulo de 2 mm en el segmento basal lateral del LII (imagen 81). Superficies pleurales y pericardio sin alteraciones. Corazón de tamaño normal. Grandes vasos mediastínicos de calibre y trayecto normal, permeables. No se observan linfonodos mediastínicos aumentados de tamaño. Esqueleto toráxico sin evidencia de lesión ósea o traumática destructiva.
Impresión: Pequeño nódulo de naturaleza indeterminada en el LII.